TC DE TÓRAX

HALLAZGOS:
Nódulo de 2 mm. en el lóbulo superior izquierdo sin cambios. No han aparecido otros nódulos. Grandes vasos mediastinicos de configuración y calibre normal. Ateromatosis aórtica. No se observan linfonodos mediastínicos o hiliares aumentados de tamaño. Superficies pleurales normales. Catéter de quimioterapia con extremo distal en vena cava superior.

IMPRESIÓN DIAGNÓSTICA:
Examen sin cambios al comparar con estudio previo.